Hallazgos:
Árbol tráqueo-bronquial principal permeable. No se observa focos de condensación. Leve a aumento atenuación en vidrio esmerilado anterior en la base derecha y pequeña condensación subpleural, sin otra alteraciones. Fibrosis periosteofitaria . Nódulo pulmonar en el segmento basal posterior derecho de 5 mm (imagen 99). No se identifica otros nódulos mayores de 4 mm. No se observa derrame pleural ni neumotórax. Pericardio sin alteraciones. Corazón de tamaño normal. Grandes vasos mediastínicos de calibre y trayecto normales. Calcificaciones parietales aórticas. No se observa linfonodos mediastínicos aumentados de tamaño. Hemangioma de cuerpos vertebrales dorsales. Fractura de segunda, tercera y sexta costilla derecha con signos de consolidación en evolución. No se observa otras lesiones óseas traumáticas ni infiltrativas evidentes. Esteatosis hepáticas. Clips quirúrgicos en lecho vesicular.

Impresión diagnóstica:
Fracturas costales derechas. Pequeño foco de vidrio esmerilado basal derecho con mayor probabilidad contusión pulmonar. Pequeño nódulo pulmonar derecho de naturaleza indeterminada. Ateromatosis cálcica aórtica.